Tomografía computada de tórax

Descripción de hallazgos:
Tráquea y bronquios principales permeables. Leve cantidad de secreciones adosadas a la pared traqueal superior. Pulmones poco insuflados. Foco periférico de consolidación medial en el segmento anterior del lóbulo superior derecho y otros pequeños focos peribronquiales nodulares en ambos lóbulos superiores. Condensación atelectásica basal posterior bilateral. Derrame laminar bilateral. Extensa calcificación aórtica y coronaria, cirugía de revascularización miocárdica. Leve derrame pericárdico. Corazón aumentado de tamaño.

Impresión:
Múltiples focos de consolidación compatibles con focos neumónicos, algunos de contorno nodular, que sería recomendable controlar. Cardiopatía coronaria operada. Mínimo derrame pleural bilateral.